TOMOGRAFÍA COMPUTADA DE TÓRAX
HALLAZGOS: Árbol tráqueo-bronquial principal permeable, con tubo endotraqueal cuyo extremo distal se insinúa en bronquio fuente izquierdo. Grandes vasos mediastínicos de trayecto y calibre normal. Ateromatosis cálcica del cayado aortico. En relación a la pared inferior del cayado se observa un defecto de llene compatible con placa ateromatosa prominente. Pulmones hipo insuflados, con áreas de vidrio esmerilado difuso en este contexto. Imágenes de atelectasias de ambos segmento basales de lóbulos inferiores por ascenso diafragmático. No se observan imágenes de condensación. No se observa derrame pleural. No se observa linfonodos mediastínicos aumentados de tamaño. Corazón de tamaño normal. Esófago con sonda enteral avanzada hacia estómago. Nódulo tiroideo de 24 mm a derecha.
IMPRESIÓN: Pulmones hipoinsuflados con atelectasias de segmentos basales bilaterales. Nódulo tiroideo derecho.